Tomografía computada de tórax

Descripción de hallazgos:
En el cayado aórtico se observa una hiperdensidad periférica en forma de semiluna que se extiende hasta la aorta abdominal a un nivel proximal al origen de las arterias renales. Se asocia a múltiples placas de ateroma calcificadas periféricas, las cuales no determinan una estenosis significativa. No se identifican flap de disección ni formaciones aneurismáticas. La aorta ascendente mide hasta 33. La aorta descendente mide 37 mm. La aorta abdominal mide 29 mm. Normal nacimiento de los troncos arteriales supraaórticos. Tronco de la arteria pulmonar de 25 mm de diámetro. No se observan defecto de llene endoluminales sugerentes de trombos en las arterias pulmonares bilaterales. Corazón de tamaño normal. Linfonodos mediastínicos de tamaño normal. Ha aparecido derrame pleural bilateral de leve cuantía, baja densidad, mayor a izquierda y asociado a atelectasias pasivas adyacentes. No se logró identificar extravasación del medio de contraste hacia el derrame. Focos en vidrio esmerilado bilaterales, de predominio en el LSD, que pueden representar pequeñas áreas de relleno alveolar. Nódulo calcificado lingular de 5 mm . Árbol traqueo-bronquial principal permeable. Aorta abdominal, iliacas comunes, iliacas externas, internas, renales, tronco celiaco, mesentérica superior e inferior permeables, sin estenosis ni signos de disección ni formaciones aneurismáticas. Placas de ateromas calcificados periféricos aórticos y placa de ateroma hipodensa en la arteria iliaca interna izquierda que determina una estenosis de aproximadamente un 50%. Hígado de forma, tamaño y densidad normales. Sin lesiones focales evidentes. Vía biliar fina. No se visualiza la vesícula biliar. Bazo de tamaño normal. Lesión focal esplénica de 25 mm y con realce progresivo, sin cambios significativos, Páncreas, riñones y glándulas suprarrenales de tamaño normal. Quistes renales simples de hasta 40 mm, sin cambios. No se observa hidronefrosis ni nefrolitiasis. Vejiga poco distendida, con balón de sonda Foley en su interior. Útero de tamaño normal. No se observan masas anexiales. Estómago poco distendido. Intestino delgado y colon de calibre normal. No observo linfonodos mayores de 10 mm ni líquido peritoneal.

Impresión:
Hallazgos compatibles con hematoma intramural desde el cayado aórtico hasta la aorta abdominal proximal. No hay signos actuales de disección áortica, ni de extensión a vasos supraaórticos. Aparición de derrame pleural de leve cuantía, bilateral, mayor a izquierda, de baja densidad, sin evidencia de extravasación del medio de contraste. Ateromatosis calcificada aórtica y placa hipodensa en la arteria ilíaca interna izquierda. Áreas en vidrio esmerilado bilaterales, mayor en el LSD, que pueden tener un origen inflamatorio-infeccioso como primera posibilidad. Considerar dentro de los diagnósticos diferenciales focos de hemorragia alveolar. Se sugiere correlacionar con clínica. Lesión focal esplénica sin cambios. Quistes renales simples.